Informe de TC de tórax
Hallazgos: Árbol traqueobronquial principal permeable. No se observa foco de condensación ni nódulos sospechosos. Opacidad reticulares subpleurales bibasales, probablemente por hipoinsuflación. No se observan derrame pleural ni pericárdico. Corazón de tamaño aumentado Grandes vasos mediastínicos de calibre conservado. Ateromatosis aórtica. Adenopatía paratraqueal inferior derecha de 10 mm. Esqueleto torácico sin lesiones óseas destructivas. Cambio degenerativos en la columna dorsal. Pequeña hernia hiatal. Ginecomastia bilateral.
Impresión: Adenopatía mediastínica. Ateromatosis aórtica. Hernia hiatal. Aumento de tamaño de cavidades cardiacas